Hallazgos:
Tráquea y bronquios principales permeables. Parénquima pulmonar bien insuflados, sin imágenes de condensación, ni nódulos. Fina banda de atelectasia en ambas bases. Superficies pleurales, pericardio sin alteraciones. Corazón y grandes vasos mediastino de calibre y trayecto normal, timo de tamaño normal para la edad. No hay adenopatías mediastínicas. No se demostró lesiones óseas destructivas en el tórax.

Impresión:
Tomografía computada de tórax sin hallazgos de significado patológico.